Tomografía computada de tórax
Hallazgos: Examen técnicamente limitado por artefacto de movimiento respiratorio. En estas condiciones se identifica: Árbol traqueo-bronquial principal permeable. Pulmones adecuadamente insuflados, sin imágenes de condensación ni nódulos mayores a 4 mm. Mínimos fenómenos atelectásicos bibasales. Leve enfisema paraseptal. No se observa derrame pleural. Corazón de tamaño normal. Pericardio sin alteraciones. Grandes vasos mediastínicos de trayecto y calibre normales. No se observa linfonodos mediastínicos aumentados de tamaño. Esqueleto torácico sin lesiones traumáticas ni infiltrativas evidentes.
Impresión: Leve enfisema parasaptal. Mínimos fenómenos atelectásicos bibasales.